Hallazgos:
Tráquea y bronquios principales permeables. Pulmones adecuadamente insuflados. Atelectasias subsegmentarias en ambos lóbulos inferiores. Han aparecido opacidades en vidrio esmerilado, de predominio peribroncovascular en los segmentos basales de los lóbulos inferiores. Han disminuido las opacidad en lóbulo medio. Tenues atelectasias subsegmentarias bibasales No se observa dilatación bronquial o panal. No han aparecido nódulos pulmonares de aspecto sospechoso. Superficies pleurales sin alteraciones. Corazón de tamaño normal. Leve engrosamiento del pericardio. Aorta de calibre y trayecto normal. Arteria pulmonar aumentada de calibre, mide 31 mm de diámetro. La relación arteria pulmonar - Aorta es mayor de 1, sin cambios. No se observan linfonodos aumentados de tamaño. Esqueleto torácico sin lesiones traumáticas ni infiltrativas evidentes. Pequeña hernia hiatal.

Impresión:
Opacidades en vidrio esmerilado en segmentos basales de los lóbulos inferiores y escasas en el lóbulo medio, que sugiere un compromiso pulmonar incipiente de su enfermedad. Aumento de calibre de la arteria pulmonar que puede ser secundario a hipertensión pulmonar, sin cambios. Pequeña hernia hiatal.